Tomografía computada de tórax
Hallazgos: Árbol traqueobronquial principal permeable. Escasas secreciones traqueales bajas y leve engrosamiento bronquial difuso. Foco de condensación periférico en el segmento posterior del LSD, se asocia a bronquielectasias en su aspecto posterior. Leve engrosamiento septal liso en LSI y LID. Disminución de volumen de lóbulos inferiores con atelectasias subsegmentarias. Enfisema centroacinar confluente y paraseptal sustancial. Superficies pleurales sin alteraciones. Dilatación biauricular. Ateromatosis coronaria. Leve derrame pericárdico. Tronco de la arteria pulmonar mide 31 mm. Restantes grandes vasos mediastínicos de calibre normal. Ateromatosis aórtica y de troncos arteriales supraórticos. Adenopatías hiliar derecha, paratraqueales inferiores, paraaórtica, subaórtica y subcarinal de hasta 14 mm. Adenopatías retrocrurales de hasta 9 mm y epipericárdicas derechas de hasta 7 mm. Adenopatías axilares izquierdas de hasta 20 mm. Esqueleto torácico sin lesiones de aspecto agresivo. Cambios degenerativos de la columna dorsal. Secuelas de fractura costales izquierdas. Disminución de la densidad hepática.
Impresión: Foco de condensación único en la periferia del LSD. Dentro del diagnóstico diferencial considerar infarto y neoplasia, parece menos probable origen inflamatorio/infeccioso. Adenopatías hiliares derechas, mediastínicas y axilares izquierdas. Enfisema pulmonar severo. Signos de congestión pulmonar. Leve derrame pericárdico. Dilatación biauricular y del tronco de la arteria pulmonar. Ateromatosis aortocoronaria y supraórtica. Esteatosis hepática.